ANTECEDENTES:
Shock mixto. Pielonefritis. Isquemia crítica de EI derecha.

HALLAZGOS:
Aorta torácica de trayecto y calibre conservado. Placas de ateroma en la pared aórtica, sin signos de complicación. Troncos supraaórticos permeables de calibre normal. Corazón de tamaño normal. Hipodensidad en la pared septal y apical especialmente visible en los cortes en fase venosa. En relación al músculo papilar inferior también se observa una tenue hipodensidad inespecífica. El tronco de la arteria pulmonar mide 26 mm. Vía venosa con extremo en vena cava superior. Retornos venosos pulmonares y sistémicos normales. Tubo traqueal bien situado. Tráquea y bronquios permeables. Opacidad de aspecto atelectásico y condensación posterior bilateral, simétrica. No se observa derrame pleural. Esófago distendido, con una sonda Foley en su interior, cuyo extremo se encuentra en el estómago. Tiroides heterogénea y disminuida de tamaño. No se observan lesiones óseas.

IMPRESIÓN:
Atelectasia y condensación posterior en los lóbulos inferiores. Hipodensidad en la pared septal y apical del VI que puede corresponder a una isquemia o secuela isquémica.